Tomografía computada de tórax

Hallazgos:
Traquea permeable. Grandes vasos mediastínicos de calibre normal. Extenso derrame pleural bilateral mayor a izquierda. Atelectasia pasiva de ambos lóbulos inferiores y parcialmente del lóbulo medio derecho. Corazón de tamaño normal. No se observa linfonodos mediastínicos aumentados de tamaño.

Impresión diagnóstica:
Extenso derrame pleural bilateral con atelectasia pasiva de ambos lobulos inferiores.